TC DE TÓRAX
DESCRIPCIÓN DE HALLAZGOS: Tráquea y bronquios permeables. Leve engrosamiento bronquial. No se identifican focos de condensación ni nódulos pulmonares sospechosos. Opacidades lineales basales posteriores de aspecto atelectásico. Pequeño quiste aéreo aislado en lóbulo inferior izquierdo de 9 mm, sin cambios. Enfisema pulmonar centroacinar no confluente, algo mayor en lóbulo medio y lóbulo inferior izquierdo. No se observa derrame pleural ni pericárdico. Grandes vasos mediastínicos de trayecto y calibre conservado. Placas ateromatosas calcificadas en aorta y vasos coronarios. Corazón de tamaño normal. Linfonodos hiliares y mediastínicos de tamaño conservado. Pequeños linfonodos epipericárdicos de hasta 4 mm, sin cambios. Esqueleto torácico sin lesiones agresivas evidentes. Desviación escoliótica de la columna dorsal alta. Nódulo calcificado en la pared anterolateral derecha del tórax.
IMPRESIÓN DIAGNÓSTICA: Examen sin hallazgos sugerentes de compromiso pulmonar o mediastínico. Enfisema pulmonar leve. Ateromatosis aórtica y de vasos coronarios.